TC de tórax
Descripción de hallazgos: Árbol tráqueo-bronquial principal permeable. Pulmones bien insuflados, no se observan nódulos sólidos mayores a 3 mm. Opacidades lineales de aspecto atelectásico en ambas bases pulmonares. Tenue opacidad reticulares periféricas, simétricas, con gradiente apico basal. No hay panalización ni bronquiestasias por tracción. Imagen aislada de enfisema en el lóbulo inferior derecho. No se observa derrame pleural. Adenopatías mediastínicas, pretraqueales, en ventana aorto pulmonar y algunas prevasculares. Cardiomegalia con dilatación auricular izquierda, mide hasta 57 mm. Grandes vasos mediastínicos de trayecto normal. La aorta ascendente, mide 39 mm. Múltiples placas de ateroma calcificadas de la aorta en todo su trayecto intratorácico y abdominal visible, destacando una estenosis a nivel del origen de la arteria mesentérica superior. Extensa calcificación de arterias coronarias. Tronco de la arteria pulmonar dilatada, mide hasta 33 mm. Cambios degenerativos de columna dorsal.
Impresión diagnóstica: Extensas placas de ateroma calcificadas en aorta y arterias coronarias. Densidades reticulares periféricas que pueden ser propias de la edad o ser la manifestación incipiente de una enfermedad pulmonar intersticial difusa, posiblemente NSIP. Signos de hipertension pulmonar.